TC de tórax

Hallazgos:
Vía aérea principal permeable. Disminución de calibre y deformidad de los bronquios fuentes, hasta hacerse filiformes. Derrame pleural bilateral moderado, con densidad de agua, sin signos de loculación. Atelectasia parcial de los lóbulos inferiores y de la língula. No se observa neumotórax. Pequeños nódulos calcificados en el lóbulo superior derecho, benignos. No se observa condensaciones ni nódulos de morfología sospechosa. Grandes vasos del mediastino permeables y de calibre conservado, placas de ateroma parcialmente calcificadas parietales aórticas. Menor calibre la vena yugular interna y braquiocefálica izquierdas, pudiera reflejar secuela de trombosis. Corazón aumentado de tamaño, por dilatación de cámaras derechas y aurícula izquierda. Calcificaciones de los velos de la válvula aórtica y las arterias coronarias. No se observa derrame pericárdico. También hay dilatación de la vena cava inferior y las venas suprahepáticas. Linfonodos normales. Marcapasos en región pectoral izquierda, con extremo de electrodo en el tercio apical del VD en la pared septal. Esclerosis del cuerpo vertebral T10 y del sexto arco costal izquierdo. Otros focos escleróticos más pequeños en los cuerpos vertebrales T2 y T4 y arcos costales bilaterales. Fractura por aplastamiento del cuerpo vertebral L1, con leve pérdida de alineación del muro posterior vertebral.

Impresión diagnóstica:
Moderado derrame pleural bilateral. Signos de broncomalacia. Ateromatosis aortocoronaria. Cardiomegalia, a expensas de cavidades derechas. Lesiones escleróticas vertebrales y costales, posiblemente secundarias. Fractura por aplastamiento de L1.